Tomografía computada de tórax

Hallazgos:
Enfisema pulmonar paraseptal y centrolobulillar. Extenso foco de condensación comprometiendo gran parte del lóbulo inferior izquierdo. En el espesor de esta condensación se observa imágenes radiolúcidas que corresponden a zonas de enfisema respetadas. En la ventana aortopulmonar se observa algunos linfonodos discretamente aumentados de tamaño (el de mayor de aproximadamente de 12 mm de diámetro). Arbol traqueobronquial principal permeable Cámaras cardíacas de tamaño dentro de rangos normales. Calcificaciones arterias coronarias. Calcificaciones parietales aórticas. No se observa derrame pleural.

Impresión:
Enfisema pulmonar. Extenso foco de condensación del lóbulo inferior izquierdo, compatible con neumonia,. Adenopatías mediastínicas posiblemente reactivas.